Descripción de hallazgos:
Tráquea y bronquios principales permeables. Campos pulmonares bien expandidos. No hay condensaciones. Corazón de tamaño normal. No hay derrame pleural ni pericárdico. Arterias pulmonares a nivel del tronco y ramas adecuadamente contrastadas sin defectos de llene evidentes.

Impresión diagnóstica:
Examen sin alteraciones significativas.